Informe de TC de tórax
Hallazgos: Aorta torácica y abdominal visible de calibre y trayecto conservado en todos sus segmentos. No se observan zonas de estenosis ni flap de disección. Las ramas aorticas principales se encuentran permeables, de calibre normal. Tronco de la arteria pulmonar mide 22 mm de diámetro, con ambas ramas principales y ramas lobares permeables sin imágenes endoluminales sugerentes de trombos. Corazón de tamaño normal. No se observan linfonodos mediastinicos mayores de 10 mm. Superficies pleurales y pericardio sin alteraciones. Árbol traqueo-bronquial principal permeable. Pulmones bien insuflados, sin imágenes de condensación. Pequeño nódulo pulmonar calcificado de 5 mm en la periferia del segmento basal lateral del LII, de naturaleza benigna. Incidentalmente se observa nefrolitiasis bilateral con un cálculo a derecha de 4 mm y un cálculo izquierdo de 1 mm, no obstructivos. Pequeño quiste renal derecho de aspecto simple, de 6 mm. Quiste de aspecto simple renal derecho de 6 mm.
Impresión: Examen sin signos actuales de disección aórtica ni de TEP. Nefrolitiasis bilateral. Quiste simple renal derecho.